Descripción de hallazgos:
Árbol traqueo-bronquial principal permeable. Pulmones adecuadamente insuflados. Foco de condensación en el segmento medial del lóbulo medio y del lóbulo inferior izquierdo. Atelectasias subsegmentarias bibasales. Superficies pleurales y pericardio sin alteraciones. Corazón aumentado de tamaño. Ateromatosis de las arterias coronarias. Grandes vasos mediastínicos de trayecto y calibre normales. Ateromatosis aórtica y de los troncos supraaórticos. Adenopatia mediastínica pretraqueal de 14 mm de diámetro menor. Cambios degenerativos de la columna dorsal. Incidentalmente se identifica nódulo hiperdenso de 13 mm en el tercio superior del riñón izquierdo. Imágenes nodulares hipodensas, exofíticas de hasta 32 mm en el tercio superior del riñón izquierdo, que impresionan corresponder a quistes. Ateromatosis de arterias viscerales.

Impresión:
Focos de condensación en el lóbulo medio e inferior izquierdo. Atelectasias subsegmentarias bibasales. Adenopatía mediastínica pre traqueal. Ateromatosis aorto-coronaria. Nódulo renal izquierdo, que se sugiere estudiar dirigidamente.